TC de tórax

Antecedentes clínicos:
Tumor maligno del estómago. Seguimiento. Cirugía. Se dispone de examen de 10 de agosto de 2017 para comparar.

Hallazgos:
Tráquea y bronquios principales permeables. En el segmento posterior del lóbulo superior derecho se identifica una masa pulmonar lobulada de aspecto neoplásico, con realce heterogéneo, que desplaza y comprime ramas bronquiales y vasculares circundantes. El bronquio relacionado con la lesión se ubica centralmente y mide hasta 3 mm. El margen externo a 22 mm de la superficie pleural. Adyacente a la masa se aprecian áreas de engrosamiento septal, vidrio esmerilado y condensación en el mismo segmento posterior, lo que impresiona estar relacionado con obstrucción bronquial. Numerosos nódulos pulmonares bilaterales de hasta 4 mm, sin cambios significativos en su tamaño respecto al estudio previo (imágenes 50, 53, 57, 60, 99, 153, 168, 190, 227) Atelectasias subsegmentarias lineales bibasales. Moderado enfisema centrolobulillar de predominio en lóbulos superiores. No se observa derrame pleural ni pericárdico. Corazón de tamaño normal. Grandes vasos mediastínicos de calibre y trayecto normales. Ateromatosis aortocoronaria y de vasos supraaórticos. Adenopatía hiliar derecha que contacta con la masa descrita, mide 16 mm en el eje menor. Pequeño linfonodo en la cadena mamaria izquierda de 2 mm. Esqueleto torácico sin lesiones traumáticas ni infiltrativas. Cambios degenerativos en columna dorsal. Nódulo hipodenso en el lóbulo tiroideo derecho y un nódulo con calcificación periférica en el lóbulo izquierdo.

Impresión:
Masa pulmonar en el lóbulo superior derecho, que impresiona corresponder a una neoplasia primaria pulmonar. Condensación en el segmento posterior del lóbulo superior derecho, adyacente a la lesión neoplásica descrita de aspecto post obstructivo. Adenopatía hiliar derecha. Nódulos pulmonares bilaterales sin variaciones. Enfisema centrolobulillar moderado. Ateromatosis aortocoronaria y de vasos supraaórticos.